TC de tórax
Hallazgos: Examen técnicamente adecuado, con buena opacificación de la arteria pulmonar y sus ramas. No se observan defectos de llene en el árbol arterial pulmonar compatibles con trombos. Tronco de la arteria pulmonar de 24 mm de diámetro. Cámaras cardíacas de tamaño conservado, con relación VD/VI < 1. Trombosis venosa crónica de la vena yugular interna derecha. Desarrollo de colaterales a nivel cervical. Resto de los grandes vasos mediastínicos sin alteraciones. No se observan linfonodos mediastínicos aumentados de tamaño. Superficies pleurales y pericardio sin alteraciones. Árbol traqueo-bronquial principal permeable. Engrosamiento bronquial difuso de los bronquios de LSD y LM. Cambios postquirúgicos en el lóbulo superior derecho. Nódulos pulmonares de hasta 5 mm en el segmento basal lateral del LII (imagen 171) sin cambios significativos. No se observa el nódulo en el segmento basal posterior del LII. Bandas atelectásicas subsegmentarias basales bilaterales. Esqueleto torácico sin lesiones traumáticas ni infiltrativas evidentes.
Impresión diagnóstica: Examen sin evidencias de tromboembolismo pulmonar. Trombosis venosa crónica de la vena yugular interna derecha. Nódulos pulmonares bilaterales de naturaleza indeterminada.